Tomografía computada de tórax

Hallazgos:
Vía aérea principal permeable. Bronquiectasias cilíndricas en língula y lóbulo medio. Persiste el extenso panal y bronquiectasias por tracción bilateral periférico, con predominio basal y también compromiso de los segmentos anterolaterales de los lóbulos superiores, de similar extensión que en estudio previo. Pequeños focos de relleno alveolar asociados a bronquiolectasias por tracción en las regiones posteriores de los lóbulos superiores, también sin cambios No se observa focos de condensación ni nódulos sospechosos. No se identifica derrame pleural ni neumotórax. Corazón de tamaño normal. No se observa derrame pericárdico. Grandes vasos mediastínicos de trayecto normal. Persiste el aumento de calibre del tronco de la arteria pulmonar hasta 32 mm. Calcificaciones parietales aórticas. No se observa adenopatías mediastínicas. Linfonodos calcificados retrocrurales y retroperitoneales. Esófago algo dilatado y hernia hiatal por deslizamiento, sin cambios. No se observa lesiones traumáticas ni destructivas en el esqueleto torácico. No hay cambios en las calcificaciones retroperitoneales y retrocrurales izquierdas.

Impresión:
Control de enfermedad pulmonar difusa con patrón consistente con neumonía intersticial usual (UIP), sin cambios significativos respecto a estudio previo. Dilatación de la arteria pulmonar. Hernia hiatal.